Descripción de hallazgos:
Tráquea y bronquios de calibre normal, permeables. Bandas atelectásicas subsegmentaria en ambos lóbulos inferiores. No se identifican áreas de condensación ni lesiones nodulares pulmonares. No se observa derrame pleural. Corazón de tamaño normal. Arteria pulmonar de calibre conservado. Aorta de calibre y trayecto normales. Tronco vasculares supraaórticos de calibres conservados. Timo sin lesiones. Glándula tiroides con pequeños nódulos hipodensos bilaterales no mayores de 6 mm. Hernia del hiato por deslizamiento. No se identifican lesiones óseas. Edema del tejido celular subcutáneo en las partes blandas dorsal, en relación a la inserción acromial del trapecio a izquierda.

Impresión:
Edema las partes blandas en sitio inserción acromial del trapecio a izquierda. Bandas atelectásicas subsegmentaria en ambos lóbulos inferiores. Tiroides multinodular. Pequeña hernia hiatal.